Descripción de hallazgos:
Árbol tráqueo-bronquial principal permeable. Grandes vasos mediastínicos sin alteraciones. Tronco de la arteria pulmonar de calibre en el limite normal superior. Pulmones bien insuflados, sin imágenes de enfisema No se observa derrame pleural. No se observa linfonodos mediastínicos aumentados de tamaño. Corazón de tamaño normal.

Impresión:
Sin signos de enfisema pulmonar.